TC de tórax
Descripción de hallazgos: Árbol traqueobronquial principal permeable. Nódulo sólido de 8 mm en el segmento basal lateral del lóbulo inferior derecho, sin cambios (imagen 122). Nódulo sólido de 4 mm en el segmento apical del lóbulo superior derecho, sin cambios (imagen 26). Nódulo sólido de 5 mm en el segmento basal lateral del lóbulo inferior derecho de reciente aparición (imagen 120). Opacidades apicales bilaterales. No se observan focos de condensación. Superficies pleurales y pericardio sin alteraciones. Corazón de tamaño normal. Grandes vasos mediastínicos de trayecto y calibre normal. Origen común del tronco braquiocefálico y arteria carótida común izquierda. Linfonodos mediastínicos de tamaño normal. Esqueleto torácico sin lesiones infiltrativas ni traumáticas evidentes. Catéter reservorio de quimioterapia a nivel pectoral izquierdo con extremo distal en vena cava superior.
Impresión: Nódulos pulmonares derechos, uno de ellos de reciente aparición.